Informe de TC de tórax

Hallazgos:
Árbol traqueo-bronquial principal permeable. Escasas bronquiectasias en el LSI. Pulmones adecuadamente insuflados, sin imágenes de condensación. Tenues opacidades nodulares centrolobulillares superiores compatible con una bronquiolitis respiratoria. Nódulo sólido de 10 mm casi completamente calcificado, en segmento apicoposterior izquierdo, con bandas de tejido de aspecto cicatricial que están contacto con pleura adyacente y la retraen. Enfisema pulmonar leve. Engrosamiento pleural apicoposterior izquierdo de aspecto cicatricial. No se observa derrame pleural. Corazón de tamaño normal. Pericardio sin alteraciones. Grandes vasos mediastínicos de trayecto y calibre normales. Carótida izquierda emerge desde el tronco braquiocefálico. No se observan linfonodos mediastínicos aumentados de tamaño. Linfonodos mediastínico e hiliar izquierdo calcificado. Esqueleto torácico sin lesiones traumáticas ni infiltrativas evidentes. Nódulo suprarrenal izquierdo de 19 mm, posiblemente un adenoma.

Impresión:
Nódulo pulmonar superior izquierdo de aspecto benigno. Bronquiectasias en el lóbulo superior izquierdo. Enfisema centrolobulillar leve. Signos de bronquiolitis respiratoria.